TOMOGRAFÍA COMPUTADA DE TÓRAX

HALLAZGOS:
Vía aérea principal permeable. Tapones mucosos en bronquios segmentarios y subsegmentarios basales posteriores del lóbulo inferior izquierdo. Bandas parenquimatosas cicatriciales en lóbulo superior derecho y lóbulo inferior derecho. Tenue vidrio esmerilado difuso en los lóbulos superiores y segmentos superiores de lóbulos inferiores. Pequeños nódulos pulmonares bilaterales, el mayor de 6 mm en el segmento lateral del lóbulo medio, todos sin cambios. No han aparecido otros nódulos. Atelectasia parcial de los lóbulos inferiores. Leve derrame pleural bilateral mayor derecha, no presente en examen previo. Grandes vasos mediastínicos permeables y de calibre conservado. Calcificaciones parietales aórticas y en troncos supraaórticos. Corazón levemente aumentado de tamaño a expensas de las aurículas. Calcificaciones coronarias. No se observa derrame pericárdico. Imagen hipodensa en el lumen de la orejuela izquierda, impresiona más bien corresponder a artefacto por flujo enlentecido. No se observa adenopatías. Fractura con signos de consolidación en evolución del cuarto arco costal anterior derecho y secuela de fractura del noveno arco lateral derecho. No se observa lesiones óseas infiltrativas. Signos de esófago - entero anastomosis, sin masas adyacentes.

IMPRESIÓN:
Leve derrame pleural bilateral. Tenue vidrio esmerilado bilateral, que puede ser de origen inflamatorio. Pequeños nódulos pulmonares bilaterales, sin cambios. Ateromatosis aortocoronaria. Cardiomegalia.